Hallazgos:
Árbol traqueo-bronquial principal permeable. Pulmones adecuadamente insuflados, sin imágenes de condensación. Pequeñas bandas atelectásicas subsegmentarias bibasales. Se observan dos nódulos sólidos de 4mm en el segmento basal medial y basal posterior derechos, y otro de 4mm en el segmento basal medial izquierdo. Superficies pleurales y pericardio sin alteraciones. Corazón de tamaño normal. Grandes vasos mediastínicos de trayecto y calibre normales. No se observan linfonodos mediastínicos aumentados de tamaño. En el margen postero lateral izquierdo del cuerpo vertebral de L1 se observa una imagen redondeada esclerótica, sin compromiso cortical ni reacción perióstica evidente.

Impresión diagnóstica:
Pequeños nódulos pulmonares sólidos bilaterales de aspecto indeterminado. Finas bandas atelectásicas subsegmentarias bibasales. Lesión esclerótica en el cuerpo vertebral de L1 de aspecto indeterminado.